HALLAZGOS: Examen técnicamente adecuado, con buena opacificación de la arteria pulmonar y sus ramas. No se observan defectos de llene en el árbol arterial pulmonar compatibles con trombos. Tronco de la arteria pulmonar de 29 mm de diámetro. Cámaras cardiacas de tamaño conservado, con relación VD/VI < 1. Grandes vasos mediastínicos sin alteraciones. No se observan linfonodos mediastínicos aumentados de tamaño. Pericardio sin alteraciones. Leve derrame pleural bilateral mayor la izquierda. Árbol traqueo-bronquial principal permeable. Pulmones adecuadamente insuflados, con leve engrosamiento septal liso de aspecto congestivo. Condensación basal izquierda que compromete parcialmente los segmentos anteromedial y posterolateral. Engrosamiento peribronco- vascular basal posterior derecho, con pequeñas condensaciones posteriores. Pequeño nódulo subpleural del lóbulo superior derecho, que mide 6 mm (imagen 100), inespecífico. Bandas atelectásicas subsegmentarias en ambas bases pulmonares. Esqueleto torácico sin lesiones.
IMPRESIÓN: Examen sin evidencias de tromboembolismo pulmonar. Condensaciones y derrame pleural en ambas bases pulmonares, de mayor cuantía a izquierda. Leve engrosamiento septal liso de aspecto congestivo.